TC de tórax

Hallazgos:
Vía aérea central permeable. Engrosamiento bronquial asociado a bronquiectasias cilíndricas en língula y lóbulo inferior izquierdo, con impactaciones mucosas distales. No observo focos de condensación. Opacidad nodular de 7 mm sólida, con leve retracción de la pleura adyacente, ubicada en el segmento posterior del lóbulo superior derecho (150). Bandas atelectásicas subsegmentarias basales izquierdas. Áreas de menor calibre vascular en el lóbulo inferior izquierdo, que pudieran reflejar atrapamiento aéreo. Superficies pleurales lisas, no observo derrame pleural ni neumotórax. Corazón de tamaño normal, sin derrame pericárdico. Calcificaciones coronarias. Grandes vasos mediastínicos permeables, de trayecto y calibre normales. Placas de ateroma parietales calcificadas y no calcificadas aórticas. No identifico adenopatías. Linfonodo calcificado paratraqueal inferior derecho. Foco esclerótico en el cual todo cuerpo vertebral dorsal, posiblemente foco de enostosis. Nódulo suprarrenal derecho de 12 mm, indeterminado y engrosamiento suprarrenal izquierdo. Engrosamiento parietal circunferencial y asimétrico de la porción visible del colon descendente, posiblemente en relación a diagnóstico de referencia.

Impresión:
Bronquiectasias izquierdas. Nódulo pulmonar del lóbulo superior derecho, de naturaleza indeterminada. Ateromatosis aortocoronaria.